TC de tórax
Descripción de hallazgos: Árbol traqueo-bronquial principal permeable. Parénquima pulmonar sin imágenes de condensación ni nódulos sospechosos. Superficie pleural y pericardio sin alteraciones. Corazón de tamaño conservado. Grandes vasos mediastínicos de trayecto normal. Dilatación de la aorta ascendente, mide 43 mm. Tronco de la arteria pulmonar de calibre conservado, mide 29 mm. Cambios patológicos de gastrectomía parcial asociado a hernia hiatal con ascenso del fondo gástrico. Linfonodos mediastínicos de tamaño conservado. No se observa lesiones óseas destructivas. Alambres de esternotomía en línea media continuos.
Impresión diagnóstica: Sin evidencia de diseminación torácica de primario conocido. Dilatación de la aorta ascendente. Hernia hiatal.